Informe de TC de tórax
Hallazgos: Árbol traqueo-bronquial principal permeable. Mínimos enfisema centrolobulillar y paraseptal en ambos campos pulmonares. No se observa focos de condensación. Finas bandas parenquimatosas en la base pulmonar izquierda. Pequeño nódulo de 2 mm en el segmento posterior del LSD (imagen 53). No se observa nódulos pulmonares sospechosos. Superficies pleurales y pericardio sin alteraciones. Corazón de tamaño normal. Grandes vasos mediastínicos de trayecto y calibre normales. Pequeñas placas ateromatosas calcificadas en la aorta. Linfonodos mediastínicos de tamaño normal. Adenopatías axilares bilaterales de hasta 20 mm de diámetro mayor izquierdo. Esqueleto torácico sin lesiones traumáticas ni infiltrativas evidentes. Pequeña hernia hiatal por deslizamiento. Disminución de los coeficientes de atenuación del parénquima hepático compatible con esteatosis. Clips quirúrgicos en lecho vesicular.
Impresión: Adenopatías axilares bilaterales. Ateromatosis aórtica. Hernia hiatal.